HALLAZGOS:
Vía aérea central y bronquios principales permeables. Tubo orotraqueal a 4,3 cm de la carina. Foco de condensación que compromete segmentos superiores y basales de ambos lóbulos inferiores. Adyacente a estos se observan focos nodulares centrolobulillares, parcheados aislados bilaterales, en vidrio esmerilado, que podrían estar en contexto de un cuadro inflamatorio infeccioso. Leve a moderado derrame pleural bilateral. Engrosamiento del intersticio periférico; subpleural, cisural y septos interlobulillares. Grandes vasos mediastínicos de trayecto y calibre normales. Cámaras cardíacas de tamaño normal. Ateromatosis calcificada de aorta toraco-abdominal. Adenopatías mediastínicas paratraqueales de hasta 11 mm de diámetro menor. Sonda enteral con extremo en estómago. Catéter venoso central con extremo en vena cava superior.

IMPRESIÓN DIAGNÓSTICA:
Condensación de segmentos superiores y basales de ambos lóbulos inferiores asociados a focos centrolobulillares en vidrio esmerilado que podrían estar en contexto de un cuadro inflamatorio infeccioso. Leve derrame pleural bilateral. Signos de edema pulmonar. Ateromatosis aórtica. Adenopatías paratraqueales.